Informe de TC de tórax

Hallazgos:
Árbol traqueo bronquial principal permeable. Estructuras vasculares mediastínicas sin alteraciones. Cámaras cardíacas de tamaño normal. Pequeño nódulo calcificado de aspecto residual del lóbulo superior derecho. No se observa derrame pleural.

Impresión:
Sin hallazgos patológicos significativos.